Descripción de hallazgos: Artefacto por movimiento respiratorio, mayor hacia la lóbulos inferiores, que degrada la calidad de la imagen. Árbol traqueo- bronquial principal permeable. Opacidades de relleno alveolar parcheadas, de distribución central, bilaterales, mayor hacia los lóbulos superiores, asociado a engrosamiento septal liso bilateral y opacidades en vidrio esmerilado. Leve derrame pleural bilateral. No se observa derrame pericárdico. Corazón de tamaño aumentado. Grandes vasos mediastínicos de trayecto y calibre normales. No se observa adenopatías mediastínicas. Esqueleto torácico sin lesiones traumáticas ni destructivas. Alambres de esternotomía en la línea media, las segunda y tercera asas están discontinuas.
Impresión: Compromiso alveolar e intersticial bilateral, compatible con edema pulmonar. Leve derrame pleural bilateral. Cardiomegalia leve.